INFORME DE TC DE TÓRAX

DESCRIPCIÓN DE HALLAZGOS:
Examen técnicamente adecuado, con buena opacificación de la arteria pulmonar y sus ramas. No se observan defectos de llene endovasculares en el árbol arterial pulmonar compatibles con trombos. Tronco de la arteria pulmonar de 24 mm de diámetro. Relación VD/VI < 1. Ambos valores en rango normal. Grandes vasos mediastínicos sin alteraciones. Placas de ateroma calcificado en aorta torácica, ramas supraaórticas y arteria descendente anterior. No se observan linfonodos mediastínicos aumentados de tamaño. Corazón aumentado de tamaño. Pericardio sin alteraciones. Árbol traqueo-bronquial principal permeable. No se identifica condensación. En el segmento posterior del lóbulo superior derecho se aprecia un nódulo sólido de 4 mm. retrospectivamente ya presente desde año 2007 sin variación. Atenuación del parenquima pulmonar levemente inhomogenea, leve enfisema. Superficies pleurales lisas. Marcapaso bicameral en la región pectoral izquierdo, con extremos de sus electrodos en aurícula y ventrículo derechos. Esqueleto torácico sin lesiones.

IMPRESIÓN:
Examen sin evidencias de tromboembolismo pulmonar reciente. Ateroesclerosis de aorta y ramas principales. Nódulo benigno en el LSD.